TOMOGRAFÍA COMPUTADA DE TÓRAX
HALLAZGOS: Árbol bronquial principal permeable. No se observan focos de condensación. Patrón reticular intersticial confluente en segmentos posteriores, de predominio basal, que corresponde a zonas de hipoinsuflación. Quiste de 7.6 mm en segmento lingular inferior (Imagen 156/294) Nódulo sólido subpleural de 6 mm ubicado en segmento lingular inferior (imagen 217) Grandes vasos mediastínicos de calibre conservado. Corazón de tamaño normal. No se observan adenopatías hiliares o mediastínicas. No se observan adenopatías cervicales inferiores y/o axilares. Esófago de aspecto tomográfico normal. Esqueleto torácico sin lesiones relevantes.
IMPRESIÓN DIAGNÓSTICA: Pequeño nódulo pulmonar izquierdo inespecífico.